TOMOGRAFÍA COMPUTADA DE TÓRAX
HALLAZGOS: Artefacto por movimiento cardíaco. Adecuado contraste de la arteria pulmonar. No se observa defectos de llene sugerentes de trombos. Tronco arterial pulmonar de calibre normal. Corazón de tamaño normal. Aorta torácica permeable y de calibre conservado. No se observa adenopatías mediastínicas. No se observa derrame pleural. Atelectasia parcial de los lóbulos inferiores. Vía aérea principal permeable. No se observa condensaciones ni nódulos pulmonares sospechosos. Esqueleto torácico sin lesiones destructivas. Mínimo enfisema de partes blandas de la pared abdominal izquierda.
IMPRESIÓN DIAGNÓSTICA: Sin evidencia de tromboembolismo pulmonar. Atelectasias bibasales.